Tomografía computada de tórax

Hallazgos:
Árbol tráqueo-bronquial principal permeable. Traquea con secreciones que se modifican con la tos. Densidades nodulares en vidrio esmerilado de predominio peribronquial de hasta 5 mm en la periferia del LID, asociado a escasos bronquiolos de paredes engrosadas. Pequeños granulomas calcificados. Grandes vasos mediastínicos de trayecto y calibre normal. Calcificaciones parietales aorticas, de arterias subclavia izquierda y coronarias. No se observa derrame pleural. No se observa linfonodos mediastínicos aumentados de tamaño. Corazón de tamaño normal. Vesicula bilar moderadamente distendida, con calculo calcificado de 9 mm. Aplastamiento del cuerpo vertebral de L1 secundario a osteopenia.

Impresión diagnóstica:
Pequeñas opacidades nodulares peribronquiales de aspecto inflamatorio en los lóbulos inferiores. Aterosclerosis aórtica y coronaria. Colelitiasis.